TC de tórax

Hallazgos:
Persisten numerosas opacidades focales pulmonares de distribución peribroncovascular, la mayoría de aspecto nodular y con bronquiolograma aéreo. Las lesiones preexistentes no han variado de tamaño en forma significativa. Las opacidades en vidrio esmerilado y nodulares descritas en exámen previo no presentan variaciones significativas. A continuación tabla resumen de lesiones comparadas: SEGMENTOS 09/07/2011 (mm) 13/12/2011 (mm) Anterior del LSD (vidrio esmerilado) 17 16.4 LID (vidrio esmerilado) 17.6 17.6 Basal lateral LII (nodular) 5,5 4,7 Apicoposterior LSI (nodular) 5 5 Anterior LSI (nodular) 8 8 Língula 12.5 12.2 Persisten imágenes de impactación mucosa en bronquios subsegmentarios levemente dilatados, en ambos campos pulmonares. No han aparecido linfonodos mediastínicos aumentados de tamaño. Las estructuras vasculares mediastínicas no presentan alteraciones, salvo algunas placas calcificadas en las paredes aórticas. Cámaras cardiacas de tamaño normal.

Impresión diagnóstica:
Enfermedad pulmonar multifocal de distribución peribronquial, con lesiones sin variaciones respecto a examen de julio 2011.